Hallazgos: Vía aérea principal permeable. No se observa focos de condensación ni nódulos pulmonares de carácter sospechoso. Bandas atelectásicas bibasales. No se identifica derrame pleural. Nódulo hiperdenso tiroideo derecho de 9 mm. Grandes vasos mediastínicos de calibre normal. Densas calcificaciones en la raíz aórtica en el seno de Valsalva derecho, que se extienden al origen y segmento proximal de la arteria CD. Calcificaciones coronarias difusas, que dan un score de calcio coronario de 846,3 UA. La aorta ascendente no presenta calcificaciones. Pequeñas calcificaciones densas en el arco aórtico, origen de los troncos supraaórticos y aorta descendente abdominal. Corazón de tamaño normal, no se observa derrame pericárdico. No se observaron adenopatías. Sin lesiones óseas de carácter agresivo.
Impresión diagnóstica: Ateromatosis aortocoronaria, con score de calcio coronario de 846 UA (muy alto riesgo). Pequeño nódulo tiroideo derecho.